Descripción de hallazgos: Árbol tráqueo-bronquial principal permeable. Grandes vasos mediastínicos de trayecto y calibre normal. Pulmones bien insuflados, sin imágenes de condensación ni nódulos. No se observa derrame pleural. Adenopatías cervicales inferiores izquierdas, paratraqueales izquierdas, periesofágicas y paracardiacas de hasta 14 mm. Corazón de tamaño normal.
Impresión: Adenopatías mediastínicas y cervicales inferiores.